DESCRIPCIÓN DE HALLAZGOS:
Árbol tráqueo-bronquial principal permeable. Grandes vasos mediastínicos de trayecto y calibre normal. Clacificaciones parietales aorticas y de arteria coronarias. Pulmones bien insuflados, sin imágenes de condensación. Nódulo sólido de 5 mm subpleural el segmento superior del lóbulo inferior derecho (imagen 153). Nódulo subsólido, de 3 mm,en el segmento anterior del lóbulo superior derecho, paracisural (imagen 115). Nódulos sólidos de 2 mm en el segmento apicoposterior del LSI. Conglomerado de pequeños nódulos centrolobulillares en el segmento anterior del lóbulo superior derecho. No se observa derrame pleural. No se observa linfonodos mediastínicos aumentados de tamaño. Corazón de tamaño normal.

IMPRESIÓN:
Nódulos pulmonares de naturaleza indeterminada. Ateromatosis aortica y de arterias coronarias.